Descripción de hallazgos: Vía aérea principal permeable. No se observan imágenes de condensación ni derrame pleural. Nódulos en segmento basal posterior derecho de 4 mm, (img.82), segmento basal lateral izquierdo de 4 mm (img. 96) y en segmento basal anterior derecho de 7 mm (img.111), sin cambios. Superficies pleurales y pericardicas sin alteraciones. Corazón de tamaño normal. Grandes vasos mediastínicos de calibre y trayecto normal. El tronco de la arteria pulmnar mide 25 mm. y la aorta ascendente mide 36 mm. No se observan linfonos mediastícos de mas de 10 mm de diametro. Esqueleto torácico sin lesiones destructivas.
Impresión diagnóstica: Nódulos pulmonares persistentes sin cambios respecto a examen previo.